Tomografía computada de tórax
Descripción de hallazgos: Árbol tráqueo-bronquial principal permeable. Nódulos pulmonares sólidos de 5 y 6 mm en segmento anterior del LSI y basal posterior LII. No se observan imágenes de condensación. No se observa derrame pleural ni neumotórax. Esófago dilatado en porciones superiores, con engrosamiento parietal concéntrico desde la carina hacia distal. Corazón de tamaño normal. Grandes vasos mediastínicos de trayecto y calibre normal. No se observa linfonodos mediastínicos aumentados de tamaño.
Impresión: Nódulos pulmonares sólidos indeterminados. Engrosamiento parietal esofágico de aspecto neoplásico